TC DE TÓRAX

DESCRIPCIÓN DE HALLAZGOS:
Aorta toracica de calibre normal, minima calcificacion de la cara inferior del arco. La distancia del esternon a: -El tronco venoso braquiocefalico: 8 mm. -La aorta ascendente: 28 mm. -El tracto de salida del VD: 18 mm. Árbol tráqueo-bronquial principal permeable. Grandes vasos mediastínicos de trayecto y calibre normal. Calcificaciones parietales aórticas y de arterias coronarias circunfleja y ascendente anterior. Pulmones regularmente insuflados, sin imágenes de condensación ni nódulos. No se observa derrame pleural. No se observa linfonodos mediastínicos aumentados de tamaño. Corazón de tamaño normal. Lesión ovalada subescapular derecha de 58 x 36 mm cuya densidad es de -85 UH. Dilatación pielocaliciaria del riñón derecho. Cortes abdominales muestran signos de esteatosis y daño hepático crónico.

IMPRESIÓN:
Ateroesclerosis cálcica aórtica y coronaria. Signos de daño hepático crónico. Lipoma subescapular derecho. Hidronefrosis derecha.